Tomografía computada de tórax

Hallazgos:
Árbol traqueobronquial principal permeable. No se identifican focos de condensación ni nódulos pulmonares de aspecto sospechoso. Atelectasia subsegmentaria en las lóbulo medio y lóbulo inferior derecho, por hipoventilación. Superficies pleurales y pericardio sin alteraciones. Corazón de tamaño normal. Grandes vasos mediastínicos de trayecto de calibre normal. Ateromatosis aórtica. No se identifican linfonodos mediastínicos mayores de 10 mm. No se observan lesiones óseas de aspecto todo agresivo.

Impresión:
Ateromatosis aórtica.